Tomografía computada de tórax
Descripción de hallazgos: Examen limitado por artefacto de movimiento cardiaco. En estas condiciones, la aorta torácica, así como las porciones visibles de sus ramas supra aórticas, se aprecian de calibre y trayecto conservados en todos sus segmentos, permables. No se aprecia flap de disección, dilataciones aneurismáticas ni signos de sangrado activo. Tronco de la arteria pulmonar de 25 mm de diámetro, normal, permeable. Corazón de tamaño normal. Linfonodos mediastínicos de tamaño conservado. Superficies pleurales y pericardio sin alteraciones. Árbol traqueo-bronquial principal permeable. Pulmones adecuadamente insuflados, sin imágenes de condensación ni nódulos sospechosos. Esqueleto torácico sin lesiones.
Impresión: Examen sin hallazgos significativos.